Tomografía computada de tórax
Hallazgos: Tráquea y bronquios permeables y de calibre conservado. En el lóbulo medio se observan múltiples nódulos centrolobulillares, la mayoría de ellos adoptando morfología de árbol en brote, lo que se asocia a leve engrosamiento bronquial. Atelectasia cicatricial y dilatación bronquial en la língula. No se observan nódulos pulmonares sospechosos de diseminación secundaria. La aorta ascendente mide 31 mm y la descendente 23 mm. placas calcificadas en el cayado aórtico y aorta descendente. El tronco de la arteria pulmonar principal mide 26 mm. Corazón de tamaño normal. Linfonodos hiliares y mediastínicos sin alteración. Superficies pleurales normales.
Impresión: Atelectasia cicatricial y dilatación bronquial en la língula. Signos de bronquiolitis infecciosa en el lóbulo medio. Arteriosclerosis aórtica.